Hallazgos:
Similar extensión de la disección aórtica respecto al estudio previo, con origen del flap de disección inmediatamente caudal al ostium de la arteria subclavia izquierda. Lumen falso de similar tamaño, con áreas de discreta menor densidad espontánea. Punto de entrada / re-entrada a la altura del cuerpo vertebral de T9. Diámetros de la raíz y aorta ascendente de calibre conservado, con diámetros máximos en anillo de 25 mm, porción sinusal de 30 mm, unión sino tubular de 28 mm y aorta ascendente de 38 mm. Dilatación de la aorta descendente en su tercio proximal de hasta 39 mm, sin cambios significativos. No se identifican defectos de llene en el árbol arterial pulmonar sugerentes de trombos. Cavidades cardíacas de tamaño conservado. Pericardio sin alteraciones. No se identifican adenopatías mediastínicas ni hiliares. Árbol traqueobronquial principal permeable. No se observan focos de condensación. Se han resuelto las atelectasias bibasales. Actualmente no se identifica derrame pleural. Esqueleto torácico sin lesiones de aspecto infiltrativo.

Impresión:
Control de disección aórtica Standford B, sin cambios significativos. Resolución de atelectasias basales bilaterales y del derrame pleural.